INFORME DE TC DE TÓRAX

DESCRIPCIÓN DE HALLAZGOS:
Árbol traqueo-bronquial principal permeable. Pulmones adecuadamente insuflados, sin imágenes de condensación. Nódulos subpleurales de hasta 4 mm en el segmento posterior del lóbulo superior derecho (imagen 90) y en el lóbulo medio (imágenes 133 y 176), de aspecto no agresivo. No se observa nódulos sospechosos. Superficies pleurales y pericardio sin alteraciones. Corazón de tamaño normal. Grandes vasos mediastínicos de trayecto y calibre normales. No se observa linfonodos mediastínicos aumentados de tamaño. Esqueleto torácico sin lesiones traumáticas ni infiltrativas evidentes. No se visualiza la glándula tiroides.

IMPRESIÓN:
Examen sin evidencias de diseminación secundaria.